TC de tórax

Hallazgos:
Examen técnicamente adecuado, con buena opacificación de la arteria pulmonar y sus ramas. No se observan defectos de llene en la arteria pulmonar ni en sus principales ramas. Tronco de la arteria pulmonar de 25 mm de diámetro. Cámaras cardiacas de tamaño conservado, con relación VD/VI menor a 1. Grandes vasos mediastínicos sin alteraciones. No se observan linfonodos mediastínicos aumentados de tamaño. Linfonodo calcificado subaortico. Superficies pleurales y pericardio sin alteraciones. Árbol traqueo-bronquial principal permeable. Atelectasias lineales basales izquierdas. Pulmones adecuadamente insuflados, sin imágenes de condensación. Nódulo pulmonar de 8 mm. en el LSI calcificado. Esqueleto torácico sin lesiones traumáticas ni destructivas evidentes.

Impresión:
Examen sin evidencias de tromboembolismo pulmonar. Nódulo pulmonar de 8 mm. en el LSI, de apsecto radiológico no agresivo